Hallazgos:
Árbol traqueo-bronquial principal permeable. Pulmones adecuadamente insuflados, sin imágenes de condensación. Áreas de fino retículo periférico, de predominio en lóbulos inferiores y língula, con algunas áreas quísticas y bronquiolectasias por tracción. Nódulo poligonal de 5 mm en segmento posterior del LSD, de aspecto no agresivo. Otros pequeños granulomas calcificados, menores de 3 mm. Superficies pleurales y pericardio sin alteraciones. Corazón de tamaño normal. Grandes vasos mediastínicos de trayecto y calibre normales. El tronco de la arteria pulmonar mide 21 mm. Linfonodos mediastínicos periesofágicos, paratraqueales, subcarinales y paraórticos de hasta 8 mm de eje menor. Linfonodo cervical inferior izquierdo de 7 mm de eje mayor. Pequeñas hernias diafragmáticas posteriores, con contenido adiposo. Esqueleto torácico sin lesiones traumáticas ni infiltrativas evidentes.

Impresión diagnóstica:
Linfonodos mediastínicos y cervical inferior izquierdo, levemente aumentados de tamaño, se sugiere controlar. Retículo periférico, con algunos elementos de fibrosis, con patrón de posible UIP.